Informe de TC de tórax
Hallazgos: Tráquea y bronquios principales permeables. Traqueocele posterolateral derecho, sin cambios. Enfisema pulmonar severo, de predominio centrolubillar. No se observa imágenes de condensación. Nódulo pulmonar sólido de contornos lobulados, de aproximadamente 17 mm en el segmento posterior del lóbulo superior derecho (imagen 135). Superficies pleurales y pericardio sin alteraciones. Corazón de tamaño normal. Calcificaciones en arterias coronarias. Grandes vasos del mediastino de trayecto y calibre normales. Calcificación parietal leve del arco aórtico y aorta ascendente. Masa hiliar derecha de contornos mal definidos de 7 x 4.2 cm aproximadamente, que se extiende a la región subcarinal, con áreas hipodensas, determina oclusión casi completa de los bronquios para el lóbulo medio y disminución de calibre del bronquio lobar inferior derecho y de las estructuras vasculares adyacentes. Linfonodos mediastínicos paratraqueal superior y prevascular derecho de hasta 8 mm. Tiroides aumentada de tamaño, con nódulos hipodensos bilaterales. Esqueleto torácico sin lesiones traumáticas ni destructivas. Quiste cortical renal izquierdo de 10 mm.
Impresión diagnóstica: Nódulo pulmonar del lóbulo superior derecho de aspecto neoplásico, asociado a masa hiliar derecha y subcarinal, posiblemente conglomerado de adenopatías. Enfisema pulmonar severo. Bocio nodular, sin cambios. Ateromatosis aortocoronaria.